TOMOGRAFÍA COMPUTADA DE TÓRAX

HALLAZGOS:
Árbol tráqueo-bronquial principal permeable. Grandes vasos mediastínicos de trayecto y calibre normal. Han aparecido focos de relleno alveolar en língula , lobulo superior derecho y ambos lóbulos inferiores. Derrame pleural izquierdo sin variaciones. Ha aparecido derrame pleural derecho. Adenopatías mediastínicas, paravertebrales, paracardíacas y mamarias internas y retroperitoneales, sin cambios significativos. Corazón de tamaño normal. Vía venosa subclavia derecha en aurícula derecha. Lesión osteolítica del sexto arco costal anterior izquierdo. Fracturas costales antiguas bilaterales.

IMPRESIÓN DIAGNÓSTICA:
Condensaciones pulmonares multifocales, compatibles con focos neumónicos. Derrame pleural bilateral. Adenopatías sin variaciones significativas respecto a TC previa.